Informe de TC de tórax

Descripción de hallazgos:
Árbol traqueo-bronquial principal permeable. No se observa focos de condensación. Nódulo de 3 mm (imagen 101) pericisural en el segmento posterior del LSD. Nódulo cisural izquierdo de 2 mm (imagen 116). Nódulo de 3 mm (imagen 186) en segmento basal posterior del LII. Nódulo de 2 mm en el segmento anterior del lóbulo superior izquierdo (imagen 122). Mínimo enfisema centroacinar. Superficies pleurales y pericardio sin alteraciones. Corazón de tamaño normal. Grandes vasos mediastínicos de trayecto y calibre normales. Placas de ateroma parietales aórticas y en el origen de los troncos supraaórticos. No se observa linfonodos mediastínicos aumentados de tamaño. Esqueleto torácico sin lesiones traumáticas ni infiltrativas evidentes.

Impresión:
Pequeños nódulos pulmonares bilaterales de naturaleza indeterminada. Mínimo enfisema pulmonar. Ateromatosis aórtica.